Descripción de hallazgos:
Examen técnicamente adecuado, con buena opacificación de la arteria pulmonar y sus ramas. No se observan defectos de llene en el árbol arterial pulmonar compatibles con trombos. Tronco de la arteria pulmonar de 20 mm de diámetro. Cámaras cardiacas de tamaño conservado, con relación VD/VI < 1. Grandes vasos mediastínicos sin alteraciones, con discretas placas ateromatosas calcificadas aórticas. No se observan linfonodos mediastínicos aumentados de tamaño. Superficies pleurales y pericardio sin alteraciones. Árbol traqueo-bronquial principal permeable. Pulmones adecuadamente insuflados, algunas opacidades en vidrio esmerilado basales posteriores bilaterales. Leve enfisema centrolobulillar. Se identifica una hernia de Bochdalek derecha, de contenido graso, de 32 mm de ancho que asciende 20 mm hacia al tórax. Esqueleto torácico sin lesiones traumáticas ni infiltrativas evidentes.

Impresión:
Examen sin evidencias de tromboembolismo pulmonar. Opacidades en vidrio esmerilado bibasales, mayor a derecha, pudieran estar en contexto de cuadro inflamatorio-infeccioso. Moderado enfisema pulmonar centrolobulillar. Hernia de Bochdalek derecha, de contenido graso.